Tomografía computada de tórax

Descripción de hallazgos:
Árbol traqueo bronquial principal permeable. Secreciones a nivel de la tráquea. Engrosamiento de las paredes bronquiales. Bronquiectasias cilíndricas en el lóbulo medio y algunas bronquiolectasias en el lóbulo inferior derecho. Tenues opacidades nodulares centrolobulillares y peribronquiales más evidente en el lóbulo medio y lóbulo superior derecho. No se observa focos de condensación ni nódulos sospechosos. Pequeño nódulo de 3 mm paracisural izquierdo, con aspecto de linfonodo. Nódulo de 3 mm calcificado en lóbulo superior derecho, benigno. Leve enfisema centrolobulillar y paraseptal de predominio en lóbulos superiores. No se observa derrame pleural. No se observa derrame pericárdico. Corazón de tamaño normal. Ateromatosis cálcica de arterias coronarias. Calcificación del anillo mitral. Grandes vasos mediastínicos de trayecto y calibre normales. Ateromatosis cálcica de la raíz aórtica, arco aórtico y aorta descendente. No se observa adenopatías mediastínicas. Esqueleto torácico sin lesiones traumáticas ni destructivas.

Impresión diagnóstica:
Bronquiectasias cilíndricas en lóbulo medio y algunas bronquiolectasias en el lóbulo inferior derecho. Cambios inflamatorios de la vía aérea. Leve enfisema pulmonar. Ateromatosis cálcica aortocoronaria. Calcificación del anillo mitral.